Hallazgos: Examen técnicamente adecuado, con buena opacificación de la arteria pulmonar y sus ramas. No se observan defectos de llene en el árbol arterial pulmonar compatibles con trombos. Tronco de la arteria pulmonar mide 37 mm de diámetro. Corazón levemente aumentado de tamaño, con dilatación de ambas aurículas y relación VD/VI < 1. No se observa derrame pericárdico. Grandes vasos mediastínicos sin alteraciones. Ateromatosis calcificada aórtica y de vasos supraaórticos. Catéter venoso central yugular izquierdo con extremo distal en vena braquiocefálica. No se observan linfonodos mediastínicos aumentados de tamaño. Vía aérea principal permeable con leve engrosamiento peribroncovascular bilateral y secreciones mucosas que obstruyen el origen del bronquio lobar inferior izquierdo, con permeabilidad parcial de sus bronquios segmentarios distales. Tubo traqueal en posición baja, insinuado en el bronquio principal derecho, con hiperinsuflación del balón. Condensación - atelectasia total del lóbulo inferior izquierdo con hiperinsuflación compensatoria del lóbulo superior ipsilateral. Condensación basal posterior derecha y atelectasia de los segmentos basales anterior y medial derechos. Opacidad de relleno alveolar en vidrio esmerilado periférica en el segmento lateral del lóbulo medio. Escaso derrame pleural laminar bilateral. Esqueleto torácico sin evidencia de lesiones infiltrativas.
Impresión: Examen sin evidencia tromboembolismo pulmonar. Condensación - atelectasia total del lóbulo inferior izquierdo y condensación del segmento basal posterior derecho, asociado a engrosamiento bronquial y abundantes secreciones mucosas en la vía aérea, con tapones mucosos obstructivos en el origen del bronquio lobar inferior izquierdo. Tubo traqueal en posición baja, insinuado en bronquio principal derecho, con hiperinsuflación del balón. Dilatación del tronco arterial pulmonar. Corazón levemente aumentado de tamaño con dilatación de ambas aurículas. Ateromatosis calcificada aórtica y de vasos supraaórticos.